Hallazgos:
Vía aérea principal permeable. No se observa imágenes de condensación. Atelectasias subsegmentarias en los lóbulos inferiores. Persisten nódulos pulmonares bilaterales, los que han disminuido de tamaño respecto a examen previo; a modo de ejemplo, el nódulo del segmento medial del lóbulo medio mide 9 mm (previo 13 mm). No se observa derrame pleural ni neumotórax. Aorta ascendente mide 43 mm. Corazón de tamaño conservado, con calcificaciones en plano valvular aórtico. Leve derrame pericárdico, de menor cuantía que en examen previo. Placas de ateroma parcialmente calcificadas en aorta y arterias coronarias. Linfonodos subcarinales aumentados de tamaño de hasta 20 mm, sin cambios. Imagen nodular hipodensa paratiroidea izquierda, sin variaciones.

Impresión diagnóstica:
Nódulos pulmonares bilaterales compatibles con implantes secundarios, de leve menor tamaño que en examen previo. Adenopatías subcarinales sin cambios. Dilatación de la aorta ascendente y signos de valvulopatía aórtica. Ateromatosis cálcica de aorta y arterias coronarias. Leve derrame pericárdico. Nódulo hipodenso paratiroideo izquierdo, sin cambios.